Hallazgos:
Aorta torácica permeable y de calibre normal, no se observa flap de disección, hematoma intramural ni úlceras. Tampoco cambios inflamatorios periaórticos. Troncos supraaórticos permeables y de calibre normal. Corazón de tamaño normal, no se observa derrame pericárdico. Arteria pulmonar de calibre normal, permeable, así como sus ramas principales. No se observa derrame pleural ni adenopatías. Muy pequeño nódulo hipodenso tiroideo derecho. Vía aérea principal permeable. No se observa focos de condensación ni nódulos pulmonares sospechosos. Sin lesiones óseas traumáticas o agresivas. Nódulo hipodenso cortical renal derecho de aspecto quístico. Pequeño foco de adelgazamiento parenquimatoso en el polo superior del riñón izquierdo, de aspecto cicatricial.

Impresión:
Pequeño nódulo tiroideo derecho.